Tomografía computada de tórax

Hallazgos:
Árbol traqueo-bronqueal principal permeable. Múltiples focos de vidrio esmerilado en todos los lóbulos pulmonares, de predominio periférico y hacia las bases, algunos confluyentes, con mayor compromiso en los lóbulos pulmonares derechos, donde se observa algunas zonas de relleno alveolar en segmentos superior del LID y segmentos basales posterior y lateral del LID. Superficies pleurales y pericardio sin alteraciones. Corazón de tamaño normal. Grandes vasos mediastínicos de calibre conservado. Adenopatías paratraqueales derechas superiores e inferiores, subcarinales, paraesofágica posterior derecha e hiliar derecha, de hasta 14 mm Esqueleto torácico sin lesiones de aspecto agresivo.

Impresión:
Hallazgos altamente sospechosos de neumonía COVID 19..